TC de tórax
Hallazgos: Árbol traqueo-bronquial principal permeable. Pulmones adecuadamente insuflados. No se observan imágenes de condensaciones ni nódulos pulmonares mayores a 5 mm. Superficies pleurales y pericardicas sin alteraciones. Corazón de tamaño normal. Grandes vasos mediastínicos de trayecto y calibre normales. Linfonodos mediastínicos menores de 10 mm de diámetro menor y múltiples linfonodos axilares bilaterales, sin aspecto sospechoso. Leve espondilosis dorsal, resto del esqueleto torácico sin lesiones.
Impresión: Examen dentro de rangos normales.